Tomografía computada de tórax

Hallazgos:
Patrón en mosaico bilateral, con vidrio esmerilado bilateral de distribución parcheada, sin variaciones significativas en la distribución y magnitud, asociado a bronquiectasias y bronquiolectasias por tracción y densidades centrolobulillares de predominio central y superior. Pequeños quistes pulmonares sin cambios. No ha aparecido panalización. No se observa condensaciones ni nódulos sospechosos. Superficies pleurales y pericardio sin alteraciones. Corazón de tamaño normal. Grandes vasos mediastínicos permeables y de calibre conservado. No se observa linfonodos mediastínicos ni hiliares aumentados de tamaño. Esqueleto sin lesiones destructivas ni infiltrativas evidentes.

Impresión:
Enfermedad pulmonar difusa con elementos de fibrosis en contexto de diagnóstico de referencia, sin evidencias de progresión.